Informe de TC de tórax

Hallazgos:
Árbol traqueobronquial principal permeable. No se observa imágenes de condensación. Al menos dos nódulos calcificados de menos de 3 mm, estables, benignos. No se observa nódulos mayores de 4 mm. Enfisema paraseptal y centrolobulillar leve, sin cambios. Superficies pleurales y pericardio sin alteraciones. Corazón de tamaño normal. Grandes vasos mediastínicos de calibre y trayecto normales. No se observa linfonodos mediastínicos aumentados de tamaño. Linfonodo hiliar derecho de 10 mm, inespecífico, sin cambios. Esqueleto torácico sin lesiones traumáticas ni infiltrativas evidentes.

Impresión:
Leve enfisema pulmonar.